TC de tórax

Hallazgos:
Examen técnicamente adecuado, con buena opacificación de la arteria pulmonar y sus ramas. No se identifican defectos de llene en el árbol arterial pulmonar que sean compatibles con trombos agudos. El tronco de la arteria pulmonar mide 25 mm de diámetro. Restantes grandes vasos mediastínicos de trayecto y calibre habitual. Ateromatosis calcificada de vasos supraaórticos y aorta torácica en todos sus segmentos. Cardiomegalia a expensas de cavidades izquierdas. No se observa derrame pericárdico. Calcificaciones coronarias. Tiroides aumentadA de tamaño con nódulos hipodensos en ambos lóbulos, de hasta 10 mm a derecha. Árbol traqueobronquial principal permeable. Pulmones parcialmente insuflados. Opacidades en vidrio esmerilado bilaterales peribroncovasculares difusas. Engrosamiento septal liso en ambos ápices y bases pulmonares. No se observa derrame pleural. Estructura ósea sin lesiones de aspecto agresivo. En las porciones visibles del abdomen se identifica un nódulo denso cortical renal izquierdo de 14 mm.

Impresión diagnóstica:
Examen sin evidencias de tromboembolismo pulmonar. Cardiomegalia. Ateromatosis aortocoronaria y de vasos supraaórticos. Signos de leve edema pulmonar. Bocio multinodular, se sugiere estudiar con ecografía. Nódulo denso renal izquierdo, que pudiese corresponder a un quiste con contenido hemático o proteinaceo.